Tomografía computada de tórax
Hallazgos: Árbol traqueo - bronquial principal permeable. Engrosamiento parietal de los bronquios para el lóbulo medio y los segmentos apical y posterior del LSD. Cambios post quirúrgicos de resección en cuña del LSD, con elementos de sutura en el LSD y torácica anterior. Atelectasia y condensación en segmentos posterior y anterior del LSD, y disminución parcial de volumen del lóbulo medio. Atelectasias subsegmentarias del segmento basal posterior del LII. Nódulo sólido de 3 mm en el segmento lateral del LM (Imagen 66) y nódulo sólido de 5 (Imagen 93) del segmento basal lateral del LII, sin cambios. Han aparecido dos nódulos sólidos en el mismo segmento, uno de 3 mm (Imagen 90) y uno adosado a la pleura del mismo segmento, de 3 mm, con aspecto de linfonodo intrapulmonar (Imagen 97). Derrame pleural leve en hemitórax derecho con aparente engrosamiento pleural, parcialmente evaluable en este estudio sin uso de contraste.. Corazón de tamaño normal. Leve derrame pericárdico que no estaba presente en estudio anterior. Grandes vasos mediastínicos de calibre y trayecto conservado. Tronco de la arteria pulmonar mide 24 mm. Adenopatía subcarinal de 10 mm. Linfonodos paratraqueales superiores e inferiores de hasta 7 mm. Múltiples adenopatías axilares y linfonodos subpectorales bilaterales. Catéter de quimioterapia con extremo distal en vena cava superior y reservorio en subcutáneo sobre el músculo pectoral mayor derecho. Esqueleto torácico sin lesiones destructivas.
Impresión: Cambios post quirúrgicos del LSD. Atelectasia en el LSD y en menor magnitud atelectasia en el lóbulo medio. Pequeños nódulos pulmonares de aspecto indeterminado, sin cambios. Derrame pleural leve a derecha. Derrame pericárdico leve. Adenopatías mediastínicas y axilares.